Informe de TC de tórax

Descripción de hallazgos:
Aorta torácica permeable en todos sus segmentos, no se observa flap de disección ni hematoma intramural, presenta algunas placas de ateroma parietales calcificadas en la raíz y la porción descendente. Troncos supraaórticos y origen de las arterias coronarias permeables y de calibre normal. Válvula aórtica morfológicamente con tres velos. Medidas de la aorta (en mm): Plano valvular 20 x 27, región sinusal 40 x 37 x 37, unión sinotubular 34 x 32, aorta ascendente 37 x 32, arco transverso 26 x 28, istmo 31 x 27, aorta descendente supradiafragmática 25 x 29. El tronco de la arteria pulmonar mide 26 mm de diámetro, sin trombos en sus ramas principales. Cámaras cardiacas de tamaño conservado. Opacidades reticulares y en vidrio esmerilado subpleurales bilaterales, con leve predominio basal, asociadas a aisladas bronquielectasias por tracción en el LM. No se observa panalización. No se observa focos de condensación ni nódulos pulmonares de carácter sospechoso. Árbol traqueo-bronquial principal permeable. No se observa linfonodos aumentados de tamaño. Superficies pleurales y pericardio sin alteraciones. Esqueleto torácico sin lesiones de aspecto agresivo.

Impresión:
Signos de enfermedad intersticial, con patrón indeterminado para neumonía intersticial usual. Mínima dilatación de raíz aórtica. Ateromatosis aorto-coronaria.